Informe de TC de tórax

Descripción de hallazgos:
Tráquea y bronquios principales permeables. Significativa regresión de las opacidades condensantes bilaterales visibles en último estudio, persistiendo algunas opacidades en vidrio esmerilado en ambos lóbulos superiores y pequeños focos de condensación bibasales. Ha disminuido el derrame pleural, actualmente de leve bilateral, mayor a derecha. Corazón de tamaño normal. Pericardio fino. Grandes vasos mediastínicos de trayecto calibre normales. Ateromatosis aórtica. No se observa adenopatías. Catéteres venosos yugular y subclavio derechos, con extremos distales en vena braquiocefálica derecha, sin cambios. Sonda enteral con extremo distal infradiafragmático. Corchetes en plano cutáneo abdominal Disminución de altura de los cuerpos vertebrales dorsales, sin cambios. Fracturas recientes de arcos costales medidos bilaterales, no presentes en estudio previo. Resto del fracturas costales anteriores bilaterales, sin cambios.

Impresión diagnóstica:
Disminución significativa de la opacidades pulmonares bilaterales. Leve derrame pleural bilateral, de menor cuantía. Resto sin cambios.